Tomografía computada de tórax

Hallazgos:
Árbol traqueo-bronquial principal permeable. Banda atelectásica subsegmentaria basal derecha Imágenes aisladas de enfisema centrolobulillar No se observa imágenes de condensación ni nódulos pulmonares de aspecto sospechoso. Superficies pleurales sin alteraciones. Pericardio fino. Corazón de tamaño normal. No se observa derrame pericárdico Vasos mediastínicos de trayecto y calibre conservados. Placas de ateroma parcialmente calcificadas aórticas y supraaórticos, algunas de contornos irregulares. No se observa linfonodos mediastínicos o hiliares aumentados de tamaño. Linfonodos cervicales inferiores y axilares normales. Reservorio de quimioterapia sobre el músculo pectoral mayor derecho con extremo distal del catéter en vena cava superior. No se observa lesiones óseas traumáticas ni infiltrativas.

Impresión diagnóstica:
Examen sin evidencias de recidiva o diseminación torácica. Mínimo enfisema pulmonar. Ateromatosis aórtica y supraaórticos.